TC de tórax

Descripción de hallazgos:
Tráquea y bronquios principales permeables. No se observan focos de condensación. Nódulo solido de 3 mm en segmento basal posterior izquierdo (imagen 217). No se identifican otros nódulos pulmonares mayores de 3 mm. Superficie pleural y pericardio sin alteraciones. Grandes vasos mediastínicos de trayecto y calibre normal. Tronco de arteria pulmonar mide 25 mm. Escasas calcificaciones parietales en aorta. Corazón de tamaño normal. No se observa linfonodos mediastínicos aumentados de tamaño. Esqueleto torácico sin lesiones traumáticas ni destructivas evidentes. Cambios degenerativos en segmentos torácicos bajos y lumbares. Pequeño defecto en el aspecto posterior del hemidiafragma izquierdo, con protrusión de tejido adiposo.

Impresión diagnóstica:
Pequeño nódulo solido izquierdo, indeterminado. Leve ateromatosis aortica. Hernia de Bochdalek izquierda.